Descripción de hallazgos: Los linfonodos mediastínicos no han variado de tamaño en forma significativa. Nodulo de 4 mm en el segmento posterior del lobulo superior derecho, no visible en examen previo. El patrón intersticial con elementos de fibrosis de distribución preferentemente cortical ha aumentado discretamente en el segmento superior del lobulo inferior derecho. Placa pleural calcificada en la base derecha y otra en el tercio superior de este hemitórax. Árbol traqueo bronquial principal permeable. Lobectomía inferior izquierda. No se observa signos de recidiva local, a nivel del muñón bronquial. Disminución del pequeño derrame residual en la base izquierda.
Impresión: Control de Ca pulmonar, sin evidencias de recidiva local. Pequeño nodulo pulmonar en el segmento posterior del lóbulo de aparición reciente. Enfermedad pulmonar intersticial con elementos de fibrosis y placas pleurales calcificadas.